TOMOGRAFÍA COMPUTADA DE TÓRAX
HALLAZGOS: Aorta permeable y de calibre normal en todo su trayecto, con placas no calcificadas en su porción descendente, de no más de 2 mm de espesor y de superficie regular. No se observa flap de disección, hematoma intramural ni cambios inflamatorios perivasculares. Troncos supraaórticos, tronco celíaco, arteria mesentérica superior y arterias renales permeables en su origen, sin placas de ateroma significativas. Las placas parcialmente calcificadas de la cara anterior de la aorta descendente a nivel del tronco celíaco determinan leve aplanamiento de origen de éste. Tronco arterial pulmonar permeable y de calibre normal, sin trombos en sus ramas principales. Corazón de tamaño normal. Superficies pleurales y pericardio sin alteraciones. Adherencia pleural basal lateral derecha. Ascenso de la cúpula frénica derecha. Nódulos hipodensos tiroideos bilaterales, el mayor a derecha de 14 mm. Vía aérea principal permeable. Leve engrosamiento las paredes bronquiales. Atelectasias lineales de los lóbulos medio e inferior derecho. Nódulo sólido de 8mm en el segmento basal lateral del lóbulo inferior izquierdo. Pequeñas opacidades de relleno alveolar peribroncovasculares en el segmento basal posterior del lóbulo inferior derecho. Adenopatía paratraqueal inferior derecha de 11 mm. Acentuados cambios degenerativos en columna cervical inferior, con leve pérdida de la alineación del muro posterior vertebral. Sin lesiones de aspecto infiltrativo en esqueleto torácico.
IMPRESIÓN DIAGNÓSTICA: Ateromatosis aórtica. Pequeños focos de relleno alveolar en lóbulo inferior derecho. Nódulo pulmonar basal izquierdo de naturaleza indeterminada. Bocio nodular. Pequeña adenopatía paratraqueal inferior derecha, inespecífica.